Tomografía computada de tórax

Descripción de hallazgos:
Arbol tráqueo bronquial principal permeable. Estructuras vasculares mediastinicas sin alteraciones. No se observa linfonodos mediastínicos aumentados de tamaño. No se observa nódulos pulmonares. Cámaras cardíacas de tamaño normal. No se observa derrame pleural. No observo lesiones en el esqueleto visible. Nodulo irregular de aproximadamente 2,7 cm de diámetro en la mama izquierda. Linfonodos axilares izquierdos, el mayor de aproximadamente 12 mm.